Tomografía computada de tórax
Descripción de hallazgos: Tráquea y bronquios principales permeables La masa conocida en el segmento medial del lóbulo medio, que determina amputación de ramas bronquiales y arteriales para el mismo lóbulo y atelectasia distal, así como la lesión sólida del lóbulo superior derecho presentan similar tamaño y morfología respecto al estudio previo. Múltiples nódulos pulmonares, cisurales y pleurales derechos, de distribución al azar, compatibles con metástasis, de leve mayor tamaño respecto al examen con el que se compara, algunos cavitados. A modo de ejemplo, un nódulo peribroncovascular del segmento apical del lóbulo superior derecho que mide 8 mm previamente medía 7 mm (imagen 73) y dos nódulos subpleurales del segmento posterior del lóbulo superior derecho con confluido formando una lesión de 17 mm (imagen 90). Mínimo engrosamiento septal liso basal derecho, inespecífico, sin variaciones. No se identifica derrame pleural. Cambios post pleurodesis en el lóbulo inferior derecho. Mínima cantidad líquido pericárdico. Corazón de tamaño normal. Dilatación de arteria pulmonar, mide 34 mm, sin cambios. Ateromatosis aortocoronaria y de vasos supraaórticos. No se observa linfonodos mediastínicos mayores de 10 mm. No se identifica lesiones óseas infiltrativas. Fractura de la plataforma superior del cuerpo vertebral de L1.
Impresión: Leve aumento de tamaño de los nódulos pulmonares derechos. Dilatación de la arteria pulmonar, sin cambios. Ateromatosis aortocoronaria y de vasos supraaórticos.